TOMOGRAFÍA COMPUTADA DE TÓRAX
HALLAZGOS: Árbol traqueo bronquial principal permeable. Bandas atelectásicas en el segmento anterior del lóbulo superior derecho, segmento medial del lóbulo medio y en los segmentos basales posteriores izquierdos. Atelectasia lingular inferior. No se observa imágenes de condensación. No se observa nódulos pulmonares sospechosos. Tenues densidades nodulares centrolobulillares en el lóbulo inferior izquierdo, de predominio en los segmentos basales. Otras densidades similares menos definidas en los segmentos basales del lóbulo inferior derecho. Discreto engrosamiento septal en los lóbulos superiores, inespecífico. Superficies pleurales sin alteraciones. No se observa derrame pleural. Corazón de tamaño normal. Grandes vasos mediastínicos de trayecto y calibre normales. Placas de ateroma calcificadas en aorta y vasos supraaórticos. No se observa linfonodos mediastínicos ni hiliares aumentados de tamaño. Esqueleto torácico sin lesiones traumáticas ni infiltrativas evidentes. Pequeña hernia de Bochdalek bilateral. Clips quirúrgicos a nivel gástrico.
IMPRESIÓN: Tenues nódulos centrolobulillares en lóbulos inferiores, de predominio a izquierda, sugerentes de bronquiolitis. Ateromatosis cálcica aórtica y de vasos supraaórticos.